DESCRIPCIÓN DE HALLAZGOS:
Tráquea y bronquios fuentes permeables, con disminución de calibre del bronquio fuente derecho, de menor magnitud que en examen previo. Marcado ascenso del hemidiafragma derecho, con una diferencia de aproximadamente 12 cm respecto a su contralateral. Atelectasia parcial del lóbulo inferior derecho y LM, de menor cuantía. Derrame pleural laminar derecho. No se observa neumotórax. No se observa nódulos pulmonares sospechosos. La masa mediastínica e hiliar derecha ha disminuido de tamaño, medía 57 x 61 mm en sus mayores dimensiones en el plano axial y actualmente mide 48 x 50 mm. Corazón ni y grandes vasos del mediastino sin cambios. También persisten sin cambios significativos las adenopatías cervicales inferiores derechas. Esqueleto torácico sin lesiones destructivas.

IMPRESIÓN:
Atelectasia parcial de LID y LM, de menor cuantía. Disminución de tamaño de la masa mediastínica e hiliar derecha. Resto del examen sin cambios significativos.